INFORME DE TC DE TÓRAX

DESCRIPCIÓN DE HALLAZGOS:
Artefacto de movimiento respiratorio e hipoinsuflación que limita la evaluación parenquimatosa. En este contexto se logra adecuada opacificación de la arteria pulmonar y sus ramas principales. Defecto de llene central en arteria para el segmento basal lateral del lóbulo inferior derecho y otro posible defecto en arterias subsegmentarias de la língula inferior y basal posterior del lóbulo inferior izquierdo. Arteria pulmonar de calibre normal, mide 27 mm. Retículo periférico y focos de relleno alveolar en segmento lingular inferior, con posibles bronquiectasias en este segmento, evaluación de esto último limitado por movimiento. No se observa derrame pleural ni pericárdico. Tráquea y bronquios principales permeables. Disminución del volumen del campo pulmonar izquierdo, con retracción mediastínica ipsilateral. Corazón globalmente aumentado de tamaño. Calcificaciones en arterias coronarias. Aorta de calibre normal, elongada, con placas calcificadas. Troncos vasculares supraaórticos de calibre normal, elongados. No se identifican adenopatías en mediastino. Esqueleto torácico sin lesiones agresivas evidentes. Cambios degenerativos en columna dorsal.

IMPRESIÓN:
Tromboembolismo pulmonar segmentario y subsegmentario bilateral, de aspecto agudo, con baja carga embólica. Cardiomegalia con dilatación ventricular derecha, no categórico de sobrecarga ventricular. Eventualmente evaluar con ecocardiografía. Ateromatosis aortocoronaria. Retículo y focos de relleno alveolar en língula, no caracterizables en este estudio.